Tomografía computada de tórax
Hallazgos: Árbol traqueo-bronquial principal permeable. No se observa focos de condensación. Nódulo sólido de 3 mm en el segmento basal posterior del lóbulo inferior derecho (imagen 263). Leve enfisema paraseptal en lóbulo superior derecho. No se observa derrame pleural. Corazón de tamaño normal. Pericardio sin alteraciones. Grandes vasos mediastínicos de trayecto y calibre conservados. Placas de ateroma aórticas y en arterias coronarias. No se observan adenopatías mediastínicas. En el esqueleto torácico no se observan lesiones destructivas. Espondilosis dorsal. Alambres de esternotomía continuos. Reservorio de quimioterapia con extremo distal del catéter en vena cava inferior. Hernia hiatal. Nódulos tiroideos bilaterales sin cambios significativos.
Impresión: Aparición de un pequeño nódulo en el lóbulo inferior derecho inespecífico. Resto sin cambios.